Hallazgos: Traquea y bronquios principales permeables. Ascenso y lobulación de la cúpula frénica derecha. Finas bandas atelectásicas en la base de este pulmón, posiblemente secundario al ascenso diafragmatico. No se observa derrame pleural ni signos de neumotórax. Corazón de tamaño normal. No se observa derrame pericardio. Ateromatosis calcica aórtica. No se observa linfonodos mediastinicos aumentados de tamaño.
Impresión diagnóstica: Ateromatosis calcica aórtica.